Hallazgos: Tráquea y bronquios principales permeables. Pulmones poco insuflados con gruesas bandas de atelectasia en los lóbulos inferiores, en lóbulo medio y la língula. No se reconoce de masa o nódulos pulmonares. Corazón aumentado de tamaño, en forma global, crecimiento de aurícula izquierda. Aorta torácica elongada y tortuosa. Arteria pulmonar dilatada, mide 34 mm. Moderada calcificación parietal de la aorta. No observo lesiones óseas destructivas. Se observa ateromatosis con placas parcialmente calcificadas de la aorta y las arterias coronarias.
Impresión diagnóstica: Sin evidencia de diseminación torácica. Cardiomegalia, signos de hipertensión pulmonar y crecimiento de aurícula izquierda. Ateromatosis cálcica aórtica y coronaria.